Informe de TC de tórax

Hallazgos:
Cambios postquirúrgicos de reemplazo valvular aórtico con prótesis mecánica e injerto tubular vavulado entre VD - tronco de la arteria pulmonar. Prótesis mecánica aórtica, con diámetro interno aproximado de 18,5 mm. Aorta torácica permeable y de calibre normal en todos sus segmentos, alcanza un calibre máximo de 32 mm a nivel de la aorta ascendente. Tenues calcificaciones parietales en segmento torácico ascendente. No se observan imágenes sugerentes de disección ni hematoma. La medidas de la raíz son aproximadamente: prótesis metálica con diámetro interno de 18,5 mm, porción sinusal 29 mm, unión sino tubular 26 mm. Troncos supraaórticos de configuración habitual, permeables y de calibre normal, algo elongados a derecha. Vasos coronarios permeables en su origen, sin identificar placas estenóticas en sus tercios proximales evaluables. En particular en relación a la prótesis tubular de la arteria pulmonar, se observa engrosamiento de sus velos, con al menos dos pequeñas imágenes hipodensas adheridas y que miden aproximadamente 11,7 x 6,5 mm y otra de menor tamaño de 9,3 x 5,3, está última móvil al evaluar las reconstrucciones en cine. El lumen mínimo de la prótesis tubular es de 17,5 x 16,5 mm, observándose permeable. Tronco de la arteria pulmonar levemente dilatado distal a la prótesis, mide previo a su bifurcación 30 mm. Corazón aumentado tamaño, con dilatación ventricular derecha, que alcanza diámetros sistólico de 51 mm y diastólico de 39mm en tres cámaras. Algunos linfonodos mediastínicos menores de 10 mm. Pericardio sin derrame. Distancia mínima del borde posterior del esternón a la pared del VD de 2 mm. Derrame pleural laminar izquierdo. A derecha no se observa derrame pleural. No se observan imágenes de condensación. Pequeña nódulo de 4 mm basal izquierdo (imagen 191) adyacente a los vasos. Árbol traqueo-bronquial principal permeable. Artefacto de movimiento e hipoinsuflación, que limita la evaluación parenquimatosa. En este contexto no se observan imágenes de condensación ni nódulos. Esqueleto torácico sin lesiones infiltrativas evidentes. Suturas metálicas de esternotomía en línea media, continuas. Línea venosa central izquierda, con extremo distal del catéter en aurícula derecha. En segmentos visualizados del abdomen se observa contenido hiperdenso y una calcificación en porción declive de la vesícula biliar.

Impresión diagnóstica:
Leve disminución de calibre del injerto tubular pulmonar valvulado e imágenes hipodensas adheridas a los velos, con una de ellas móvil y que pueden corresponder a vegetaciones. Prótesis metálica aórtica. Cardiomegalia, con dilatación del VD. Derrame pleural laminar izquierdo. Barro biliar y/o microlitiasis. Puede ser mejor caracterizado con ecografía.